Tomografía computada de tórax

Descripción de hallazgos:
Árbol traqueo-bronquial principal permeable. No se observa focos de condensación. Persisten tenues imágenes centrolobulillares en vidrio esmerilado en lóbulos superiores sugerentes de bronquiolitis. No han aparecido nódulos sospechosos. Superficies pleurales y del pericardio sin alteraciones. Corazón de tamaño normal. Grandes vasos mediastínicos de calibre conservado. Pequeño ateroma calcificado en el arco aórtico. No se observan linfonodos mediastínicos mayores de 10 mm. Leve insuflación de la quinta costilla derecha en su aspecto lateral sin variaciones.

Impresión:
Examen sin cambios al comparar con estudio previo. Pequeña imagen insuflante en la quinta costilla derecha sin variaciones.